HALLAZGOS: Árbol tráqueo-bronquial principal permeable. Pulmones bien insuflados, sin imágenes de condensación ni nódulos. Densidades en vidrio esmerilado bilaterales, subpleurales, en regiones posteriores y con gradiente ápico basal, con algunas bronquiolectasias por tracción. No se observa derrame pleural. Linfonodos mediastínicos aumentados de tamaño, paratraqueales, prevasculares, subcarinales, paraaórticos, hiliares, retrocrurales, cervicales y axilares, los que miden hasta 3 cms. Corazón de tamaño normal. Grandes vasos mediastínicos de trayecto y calibre normal. Placas de ateroma con calcificaciones en aorta. Pequeña burbuja aérea de 2 mm en el tronco venoso innominado izquierdo.
IMPRESIÓN: Adenopatías mediastínicas, cervicales y axilares, compatibles con desorden linfoproliferativo Signos de enfermedad pulmonar difusa con vidrio esmerilado, y escasos de elementos de fibrosis, que puede corresponder a UIP o NSIP fibrosa.